Tomografía computada de tórax
Descripción de hallazgos: Arbol traqueo-bronquial principal permeable. Discreto aumento de grosor de las paredes bronquiales. Tenues densidades centrolobulillares en ambos pulmones, particularmente en lóbulos superiores. Nódulos pulmonares sólidos bilaterales, el mayor se encuentra en el segmento basal anterior del lóbulo inferior derecho, mide 8 mm en su diámetro mayor. Los restantes nódulos son menores de 3 mm, la mayoría adosados a la superficie pleural, con aspecto de linfonodos intrapulmonares. Corazón de tamaño normal. Grandes vasos mediastínicos de trayecto y calibre conservado. Cambios degenerativos en cuerpos vertebrales ( faltaron en proyección dorsal, coronal y sagital). Hígado de forma, tamaño y densidad tomográfica conservada, presentan varios nodulos hipodensos hipodensas, el mayor mide 7 mm . Riñón izquierdo presenta una imagen de litiasis de 3 mm, y 150 UH no obstructiva.
Impresión diagnóstica: Nódulos pulmonares sólidos de aspecto indeterminado, el mayor en el lóbulo inferior derecho} Aumento de grosor de las paredes bronquiales y densidades centrolobulillares en los lóbulos superiores, estas últimas compatibles con bronquiolitis respiratoria en relación a hábito tabáquico. Nefrolitiasis izquierda no obstructiva. Nodulos hepaticos de aspecto quístico.